HALLAZGOS:
Artefacto de movimiento que limita parcialmente el estudio. Vía aérea central permeable. Extensas opacidades en vidrio esmerilado y focos de condensación de distribución predominantemente periférica, que comprometen todos los segmentos pulmonares, mayor en lóbulos inferiores. Superficies pleurales y pericardio sin alteraciones. Corazón de tamaño normal. Grandes vasos mediastínicos de calibre y trayecto normales. Pequeñas placas de ateroma cálcicas parietales en aorta descendente y origen de subclavia izquierda. Adenopatía paratraqueales inferiores de hasta 11 mm. Hernia hiatal con ascenso de parte del fondo gástrico al tórax. No se observa lesiones óseas de aspecto agresivo. Disminución de la densidad hepática en forma difusa. Dilatación de la vía biliar extrahepática, mide 16 mm en hepático común.

IMPRESIÓN DIAGNÓSTICA:
Hallazgos pulmonares altamente sugerentes de neumonía por COVID-19. Adenopatías mediastínicas de aspecto reactivo. Ateromatosis aórtica y de troncos supraaórticos. Hernia hiatal. Esteatosis hepática difusa. Marcada dilatación de la vía biliar extrahepática, sin factor obstructivo evidente en este estudio.